Informe de TC de tórax
Hallazgos: Dilatación de aorta ascendente en su porción tubular con un diámetro máximo de 50 mm. Troncos supraaórticos permeables y de trayecto normal. Medidas de la Aorta. Segmento Medida (mm) Anillo valvular aórtico 26 Porción sinusal 39 Unión sinotubular 36 Aorta ascendente 51 Cayado aórtico 26 Aorta descendente prox 27 Aorta descendente 23 Corazón de tamaño normal. Válvula aortica de morfología bicúspide con apertura valvular normal. Engrosamiento valvular. Mínima cantidad de líquido pericárdico. Tronco de la arteria pulmonar de 20 mm de diámetro. Árbol traqueo-bronquial principal permeable. Pulmones adecuadamente insuflados, parcialmente visualizados, sin imágenes de condensación ni nódulos en este estudio. Superficies pleurales visibles sin alteraciones. No se observan linfonodos mediastínicos mayores a 10 mm. Esqueleto torácico sin lesiones.
Impresión: Dilatación aneurismática de aorta ascendente con diámetro máximo de 51 mm. Válvula aórtica bicúspide.